Tomografía computada de tórax

Hallazgos:
Árbol tráqueo bronquial principal permeable. No se observan focos de condensación ni nódulos de aspecto sospechoso. Línea atelectásica subsegmentaria basal izquierda. No se observa derrame pleural ni pericárdico. Vasos mediastínicos de calibre normal. No se observan linfonodos mediastínicos aumentados de tamaño. Cambios degenerativos de columna dorsal, sin cambios respecto a estudio previo.

Impresión:
Examen sin evidencia de diseminación tumoral. Sin cambios respecto a examen previo.